TC de tórax

Hallazgos:
Árbol traqueobronquial principal permeable. Pulmones adecuadamente insuflados, sin imagen de condensación ni signos de linfangitis. Superficies pleurales, pericardio sin alteraciones. Nódulo de 3 mm en lóbulo inferior derecho (imagen 141). Nódulo de 3 mm del lóbulo superior derecho (imagen 83). Pequeñas imágenes de impactación mucosa bronquial. Los nódulos descritos no han variado, y no observo nuevos nódulos. Corazón y grandes vasos mediastínicos de calibre y configuración normal, no hay adenopatías hiliares ni mediastínicas. Reservorio subcutáneo pared torácica superior derecha con extremo de catéter en vena cava superior. Calcificación leve del arco aórtico. Espondilosis dorsal.

Impresión:
Pequeños nódulos pulmonares de naturaleza indeterminada, estables. Mínima calcificación aórtica.